Tomografía computada de tórax

Hallazgos:
Secuela actínica en el lóbulo superior derecho. No se observa foco de condensación ni nódulos pulmonares sospechosos. Opacidades lineales de aspecto residual basal derecho. No se observa derrame pleural. Grandes vasos de trayecto y calibre conservado. Arterioesclerosis aórtica. Corazón de tamaño normal. Pericardio sin alteraciones. Linfonodos mediastínicos sin cambios al comparar con estudio previo. Engrosamiento de la región mamaria derecha, asociado a cambios quirúrgicos y una imagen de partes blandas en la región axilar también sin variaciones. No se observan lesiones óseas.

Impresión:
Cambios actínicos en el lóbulo superior derecho. Adenopatía mediastínica sin variación.